TC de tórax
Descripción de hallazgos: Pulmones moderadamente insuflados. Tráquea y bronquios principales permeables, de calibre normal. No se observan focos de condensación ni nódulos pulmonares. Infiltrado reticular periférico y peribroncovascular en ambos lóbulos inferiores asociado a bronquiectasias y bronquielectasias de igual distribución. También se observa fenómenos de fibrosis en los segmentos anteriores de los lóbulos superiores, No se observa panalizacion. No se observa derrame pleural. Grandes vasos permeables. La aorta ascendente mide 26 mm y la descendente 22 mm. Tronco de la arteria pulmonar de calibre aumentado, mide 32 mm. Corazón de tamaño normal. No se observan linfonodos aumentados de tamaño.
Impresión: Signos de enfermedad pulmonar difusa con elementos de fibrosis predominantemente en lóbulos inferiores, compatible con secuela de daño alveolar difuson y/o neumonía organizada. Signos de fibrosis pulmonar en segmentos anteriores de los lóbulos superiores probablemente relacionada con ventilación mecánica prolongada. Aumento del calibre de la arteria pulmonar, que puede estar en contexto de hipertensión pulmonar.